TC de tórax
Hallazgos: Endoprótesis en cayado aortico, la aorta se observa permeable, trombo del falso lumen periprotesico sin imágenes sugerentes de endoleak. A nivel infraprotesico se observa dilatación aortica de hasta 4,2 cm. Flap de disección que se extiende desde aorta torácica, 2,7 cm distal a borde distal de la endoprótesis, hasta la aorta abdominal y se continúa con disección de la iliaca común izquierda. Se observa trombosis del falso lumen en el segmento toráxico proximal que posteriormente se permeabiliza. El tronco celiaco, la arteria mesentérica superior y la arteria renal derecha emergen del lumen verdadero, de calibre normal. A izquierda se observa además de la arteria renal principal, una arteria renal accesoria, ambas se originan del falso lumen. Arteria pulmonar permeable de calibre normal, sin imágenes sugerentes de tromboembolismo pulmonar. Corazón de tamaño normal. Linfonodos mediastínicos en ventana aortopulmonar y paratraqueales de hasta 15 mm de diámetro mayor. Traquea y bronquios principales permeables. Bandas atelectásicas subsegmentarias bibasales. No se observan focos de condenación ni masas pulmonares. No se observa derrame pleural ni neumotorax. En los cortes abdominales se observa hematoma subcapsular hepatico en relacion al segmento VII-VIII, de 18cm de diametro mayor, asociado a moderado hemoperitoneo. Quistes hepaticos.
Impresión: Hematoma subcapsular hepatico asociado a moderado hemoperitoneo. Diseccion aórtica tipo B, antigua, con endoprótesis, existiendo trombosis parcial del falso lumen. Quistes hepaticos.